TC DE TÓRAX
DESCRIPCIÓN DE HALLAZGOS: Árbol tráqueo bronquial principal permeable. No se observa foco de condensación ni derrame pleural. No se observa nódulos de carácter sospechoso. Superficies pleurales y pericardio sin alteraciones. Corazón de tamaño normal. Grandes vasos mediastínicos de trayecto y calibre normales. Calcificaciones en relación a arterias coronarias y a válvula aórtica. Placas de ateroma hipodensas aórticas. No se observa linfonodos mediastínicos aumentados de tamaño. Esqueleto torácico sin lesiones líticas ni infiltrativas evidentes. Esófago distal con cambios post quirúrgicos de anastomosis esófago - enteral.
IMPRESIÓN DIAGNÓSTICA: Sin evidencia de diseminación secundaria. Ateromatosis aortocoronaria.